Informe de TC de tórax
Hallazgos: Tráquea y bronquios principales permeables. Engrosamiento difuso de paredes bronquiales en las regiones segmentarias y subsegmentarias. No se visualizan focos de condensación ni nódulos . Superficies pleurales normales. Grandes vasos de configuración y calibre conservado. Corazón de tamaño normal. No se observa linfonodos hiliares o mediastínicos aumentados de tamaño. Nódulo suprarrenal izquierdo de 3.7 x 2.5 cm. con densidad en rango adiposo en cortes sin uso de contraste compatible con un adenoma.
Impresión: Hallazgos compatibles con enfermedad inflamatoria de la vía aérea. Adenoma suprarrenal izquierdo.